TOMOGRAFÍA COMPUTADA DE TÓRAX
HALLAZGOS: Árbol tráqueo-bronquial principal permeable. Grandes vasos mediastínicos de trayecto y calibre normal. Calcificaciones parietales aórticas. Ha desaparecido el foco de condensación del lóbulo inferior izquierdo, persistiendo solo una pequeña banda de atenuación en vidrio esmerilado residual. Pequeño nódulo periférico de 3,7 mm en el segmento apical del LSD, ya presente en examen previo y sin variaciones. No se observa derrame pleural. No se observa linfonodos mediastínicos aumentados de tamaño. Corazón de tamaño normal. Calcificaciones en arterias coronarias.
IMPRESIÓN DIAGNÓSTICA: Desaparición del foco de condensación, compatible con neumonia. Pequeño nódulo pulmonar de naturaleza indeterminada, Ateromatosis calcica aortica y coronaria